TC de tórax
Descripción de hallazgos: Examen limitado por artefacto de movimiento respiratorio. Árbol traqueo-bronquial principal permeable. Opacidades centrolobulillares mal definidas bilaterales, algunas confluentes, con menor compromiso del LID respecto a examen previo. Bandas atelectasicas bibasales y atelectasia del LII. Enfisema centrolobulillar y pasaseptal de predominio apical bilateral. Prácticamente han desaparecido los nódulos de los lóbulos superiores previamente descritos, a derecha persiste una imagen cistoidea de 5 mm. Superficies pleurales y pericardio sin alteraciones. No se observa derrame pleural. Cámaras cardiacas de tamaño conservado. Grandes vasos mediastínicos de trayecto y calibre normales. Placas de ateroma calcificadas en arco aórtico y arterias coronarias. No se observan linfonodos mediastínicos aumentados de tamaño. Esqueleto torácico sin lesiones traumáticas o infiltrativas. Sonda enteral con extremo en esófago medio, el cual presenta contenido liquido y esta dilatado.
Impresión: Opacidades nodulares centrolobulillares bilaterales de aspecto inflamatorio, con significativa disminución respecto a examen previo. Atelectasia del LII. Enfisema pulmonar. Ateromatosis cálcica aorto coronaria.